INFORME DE TC DE TÓRAX

HALLAZGOS:
Tráquea y bronquios principales permeables. Identifico tres pequeños nódulos en vidrio esmerilado de 5 mm, localizados el segmento apical del lóbulo superior izquierdo (imagen 79), en segmento anterior del lóbulo superior derecho (imagen 102) y otro en el segmento superior del lóbulo inferior izquierdo (Imagen 114). Pequeños nódulos con patrón calcificación benigna en la língula. Atelectasias subsegmentarias bibasales. Pleura y pericardio sin alteraciones. Corazón de tamaño conservado. Grandes vasos mediastínicos permeables y de calibre conservado. Catéter de quimioterapia con extremo distal en vena cava superior y reservorio en región pectoral derecha. Linfonodos mediastínicos de tamaño conservados. Tiroides aumentada de tamaño, con nódulos bilaterales, el de mayor tamaño de 16 mm a derecha No se observan lesiones óseas traumáticas ni destructivas en esqueleto torácico

IMPRESIÓN:
Nódulos pulmonares subsólidos, indeterminados. Bocio nodular.